INFORME DE TC DE TÓRAX

HALLAZGOS:
Como hallazgo principal del estudio encontramos innumerables nódulos pulmonares distribuidos al azar de distintos tamaño, algunos cavitados. Aorta y arteria pulmonar de calibre normal. Adenopatías mediastínicas en la región subaórtica de hasta 10 mm. No observo lesiones óseas sospechosas.

IMPRESIÓN:
Numerosos nódulos pulmonares compatibles con implantes secundarios. Adenopatía mediastínica probablemente en este mismo contexto.